Informe de TC de tórax
Hallazgos: Aorta torácica de calibre y trayecto conservados en todos sus segmentos. Segmento Medida (mm) Anillo valvular aórtico 20 Porción sinusal 33 Unión sino-tubular 26 Aorta ascendente proximal 29 Aorta ascendente distal 24 Arco aórtico distal 24 Istmo 22 Aorta descendente 22 Aorta infradiafragmática 19 Aorta a la altura del tronco celíaco 20 Aorta a la altura de la arteria mesentérica superior 20 Tronco de la arteria pulmonar de 20 mm de diámetro. Corazón de tamaño normal. Linfonodos mediastínicos de tamaño normal. Superficies pleurales y pericardio sin alteraciones. Árbol traqueo-bronquial principal permeable. Pulmones adecuadamente insuflados, sin imágenes de condensación ni nódulos. Esqueleto torácico sin lesiones. Incidentalmente de se observa en los cortes de abdomen superior, sobredistención vesicular, mide 101mm de diámetro longitudinal y 49mm de diámetro transverso, con un cálculo en el bacinete parcialmente calcificado de 12mm de diámetro. Quiste hepático del segmento II de 25mm de diámetro. Quiste de aspecto simple renal derecho de 11mm.
Impresión: Examen sin evidencia de lesión aórtica. Sobredistención vesicular con un cálculo en el bacinete que puede estar en contexto de colecistitis aguda o ayuno prolongado. Complementar estudio con US. Colecistolitiasis. Quiste hepático y quiste renal derecho.